Descripción de hallazgos: Examen limitado por artefacto de movimiento respiratorio e hipoinsuflación. Tráquea y bronquios permeables. Posible leve engrosamiento del intersticio subpleural bilateral. Derrame pleural bilateral leve a izquierda y moderado a derecha, este último con espesor de hasta 35 mm. Atelectasias segmentarias basales asociadas. No se reconocen imágenes de condensación ni nódulos pulmonares mayores 5 mm. Bandas atelectásicas subsegmentarias en lóbulos superiores. Corazón aumentado de tamaño. Grandes vasos mediastínicos de calibre normal. Algunas placas hipodensas parcialmente calcificadas en aorta y placas calcificadas en vasos supraaórticos. Calcificaciones en el plano valvular aórtico. Catéter venoso epicutáneo derecho con extremo distal en aurícula derecha. No se identifican adenopatías mediastínicas ni axilares. Escasas neumomediastino y enfisema del plano celular subcutáneo y muscular de la pared anterior y derecha del tórax. Extenso cambios degenerativos de la columna dorsal y en articulaciones glenohumerales bilaterales, mayor a derecha con signos de subluxación y calcificaciones tendineas periarticulares. No se identifican lesiones óseas infiltrativas evidentes.
Impresión: Derrame pleural bilateral, de moderada cuantía derecha, con atelectasias bibasales asociadas. Ateromatosis aórtica y de vasos supraaórticos. Escaso neumomediastino y enfisema de las partes blandas del tórax.